TC de tórax

Hallazgos:
Vía aérea principal permeable, con algunas secreciones en los bronquios fuentes. No se observa focos de condensación. Opacidades reticulares pulmonares bilaterales periféricas de predominio basal, asociadas a vidrio esmerilado, engrosamiento septal y bronquiectasias y bronquiolectasias por tracción, sin panalización. Leve enfisema paraseptal bilateral. Patrón micronodular pulmonar bilateral de distribución perilinfática, con predominio en los lóbulos superiores, algunos confluyen y se encuentran calcificados. No se identifica nódulos pulmonares de carácter sospechoso. Se ha resuelto el derrame pleural derecho. Catéter de drenaje con extremo distal sobreproyectado en la región posterolateral basal del espacio pleural derecho. Derrame pleural laminar izquierdo. No se observa neumotórax. Grandes vasos mediastínicos de calibre conservado. Corazón de tamaño normal. Leve derrame pericárdico. Calcificaciones en arterias coronarias. Linfonodo prevascular izquierdo de 12 mm e hiliar derecho de 13 mm, la mayoría de los linfonodos hiliares y mediastínicos están calcificados. Esqueleto torácico sin lesiones destructivas.

Impresión:
Resolución del derrame pleural derecho. Derrame pleural laminar izquierdo. Enfermedad pulmonar difusa fibrosante con patrón de posible UIP. Patrón micronodular perilinfático y linfonodos mediastínicos e hiliares calcificados, compatibles con neumoconiosis (silicosis). Leve enfisema pulmonar. Ateromatosis coronaria. Leve derrame pericárdico.